DESCRIPCIÓN DE HALLAZGOS:
Árbol traqueo-bronquial principal permeable. Extenso compromiso en vidrio esmerilado bilateral difuso con opacidades lineales basales laterales, algunas de las cuales corresponden a atelectasias pulmonares. Retículo intralobulillar en el segmento apical del lóbulo inferior derecho y lóbulo medio. Hacia los lóbulos superiores el vidrio esmerilado es de predominio centrolobulillar . Escasa dilatación bronquial basal. No se observan áreas de panalización. Bandas parenquimatosas bibasales. Escasas áreas de menor atenuación en el parénquima. No se observan nódulos de aspecto sospechoso. No se identifica derrame pleural. Superficies pleurales y pericardio sin alteraciones. Corazón de tamaño normal. Grandes vasos mediastínicos de trayecto y calibre normales. Linfonodos mediastínicos levemente aumentados de tamaño. Esqueleto torácico sin lesiones traumáticas ni infiltrativas evidentes.

IMPRESIÓN DIAGNÓSTICA:
Extenso compromiso de predominio en vidrio esmerilado bilateral. En el contexto de una enfermedad aguda plantea el diagnóstico diferencial de un compromiso infeccioso atípico por germen oportunista. Un distress respiratorio o una hemorragia alveolar parece menos probable. En el contexto de un cuadro subagudo se puede plantear una enfermedad intersticial inconsistente con UIP.